INFORME DE TC DE TÓRAX
HALLAZGOS: Artefacto de movimiento respiratorio. Tráquea y bronquios principales permeables. Tubo endotraqueal a 72 mm de la carina. Atelectasias de lóbulos inferiores con mayor compromiso del lóbulo inferior izquierdo. No se observa nódulos sospechosos. Leve derrame pleural bilateral, mayor a izquierda. Corazón aumentado de tamaño. Pericardio sin alteraciones. Calcificaciones en arterias coronarias. Grandes vasos mediastínicos de trayecto y calibre normal. Ateromatosis calcificada en arco aórtico. No se observa linfonodos mediastínicos mayores de 10 mm. Hernia hiatal por deslizamiento, con fondo gástrico ascendido al tórax. No se observa lesiones óseas de aspecto agresivo. Acuñamiento de quinta vértebra dorsal, signos de discopatía dorsal multisgementaria. Marcapasos en cuadrante superior izquierdo del tórax con electrodo en ventrículo derecho. Catéter venoso central derecho insinuado en tronco venoso braquiocefálico derecho. Sonda enteral avanzada bajo el diafragma.
IMPRESIÓN: Atelectasias en lóbulos inferiores. Leve derrame pleural bilateral. Cardiomegalia. Tubo endotraqueal en posición alta. Ateromatosis aortocoronaria. Hernia hiatal.